TC de tórax
Hallazgos: Árbol tráqueo-bronquial principal permeable. Grandes vasos mediastínicos de trayecto y calibre normal. El tronco de la arteria pulmonar mide 19mm. La aorta ascendente mide 23mm y su porción descendente 18mm. Pulmones moderadamente insuflados, sin imágenes de condensación ni nódulos. Pequeña atelectasia subsegmentaria basal posterior izquierda. Leve derrame pleural bilateral. No se observa linfonodos mediastínicos aumentados de tamaño. Corazón de tamaño normal.
Impresión diagnóstica: Examen sin signos de diseminación intratoracica.